INFORME DE TC DE TÓRAX
HALLAZGOS: Examen técnicamente adecuado, con buena opacificación de la arteria pulmonar y sus ramas. No se observan defectos de llene en el árbol arterial pulmonar compatibles con trombos. Tronco de la arteria pulmonar de 26 mm de diámetro. Cámaras cardiacas de tamaño aumentado, con relación VD/VI < 1. Grandes vasos mediastínicos sin alteraciones. Linfonodos mediastínicos e hiliares aumentados de tamaño de contornos mal definidos. Superficies pleurales y pericardio sin alteraciones. Árbol traqueo-bronquial principal permeable. Pulmones adecuadamente insuflados. Engrosamiento bronquial bilateral asociado a extensas imágenes de aumento de atenuación en vidrio esmerilado y engrosamiento septal de predominio basal. Esqueleto torácico sin lesiones.
IMPRESIÓN: Examen sin evidencias de tromboembolismo pulmonar. Cardiomegalia. Signos de edema pulmonar.